Informe de TC de tórax

Hallazgos:
Árbol traqueobronquial principal permeable. No se observa imágenes de condensación ni nódulos pulmonares mayores de 4 mm. No se observa derrame pleural. Corazón de tamaño conservado. Pericardio normal. Grandes vasos mediastínicos del trayecto y calibre normales. Algunas placas de ateroma hipodenso parcialmente calcificado. No se observa linfonodos mediastínicos aumentado de tamaño. No se aprecia lesiones óseas destructivas. Se identifica cage C5-C6. Persiste nódulo en el istmo tiroideo de 11 mm, sin cambios.

Impresión:
Examen sin evidencia de diseminación torácica de primario conocido. Ateromatosis aórtica calcificada.